TOMOGRAFÍA COMPUTADA DE TÓRAX

DESCRIPCIÓN DE HALLAZGOS:
Tráquea y bronquios permeables, de calibre normal. Ha aparecido un nódulo de 4 mm en el lóbulo medio, subpleural, que no estaba presente en estudios anteriores. El resto de los nódulos permanece sin cambios. También se observa una opacidad nodular adyacente a la superficie diafragmática de 10 mm que no estaba presente en exámenes anteriores. No se observan focos de condensación. Superficies pleurales normales. Grandes vasos de trayecto y calibre conservado. Corazón de tamaño normal. Leve cantidad de líquido pericárdico. Linfonodos hiliares y mediastínicos de tamaño normal. No se observan lesiones óseas destructivas.

IMPRESIÓN:
Ca renal operado. Nódulo en el lóbulo medio y opacidad nodular adyacente a la superficie diafragmática que no estaban presentes en estudios anteriores. Se sugiere controlar.